TC de tórax
Hallazgos: Árbol traqueo-bronquial principal permeable. Pulmones sin imágenes de condensación. Nódulo sólido de 6 mm en el segmento basal lateral del lóbulo inferior derecho(imagen 72). Nódulo calcificado 6 mm en el segmento lateral del lóbulo medio (imagen 87). Superficies pleurales y pericardio sin alteraciones. Corazón de tamaño normal. Escasa ateromatosis aortica. Grandes vasos mediastínicos de trayecto y calibre normales. Linfonodos mediastínicos levemente aumentados de tamaño, uno paratraqueal superior y otro inferior derecho. Adenopatías hiliares bilaterales, la mayor de ellas de 13 mm a derecha. Adenopatías cervicales inferiores derechas de hasta 14 mm en el eje menor. Linfonodo periesofágico inferior levemente aumentados de tamaño. Esqueleto torácico sin lesiones traumáticas ni infiltrativas evidentes.
Impresión: Nódulo sólido en lóbulo inferior derecho, de aspecto indeterminado. Adenopatías hiliares y mediastínicas. Adenopatías cervicales inferiores derechas.